Hallazgos: Adecuada expansión de ambos campos pulmonares. No se observan focos de condensación, masas ni nódulos. Tráquea y bronquios principales permeables. En el mediastino anterior se observa una masa tímica izquierda parcialmente lobulada con algunas áreas quísticas que mide 27 x 33 mm. de diámetro transverso. Algunos linfonodos pre-vasculares de hasta 7 mm. No se observan adenopatías mediastínicas ni nódulos pleurales. Estructuras vasculares mediastínicas de calibre y trayecto conservado. Corazón de tamaño normal. El estudio en ventana ósea no muestra lesiones traumáticas ni destructivas.
Impresión diagnóstica: Masa del mediastino anterior dependiente del lóbulo izquierdo del timo. Por el antecedente de Miastenia gravis, lo mas probable es que corresponda a un timoma.